Tomografía computada de tórax

Hallazgos:
Vía aérea principal permeable. No se observa focos de condensación ni nódulos sospechosos. No se observa derrame pleural. Superficies pleurales lisas. Grandes vasos mediastínicos de calibre y trayecto normales, con placa de ateroma mixtas parietales aórticas. Corazón de tamaño normal. Linfonodos mediastínicos de tamaño normal. Pequeña hernia diafragmática posterior derecha con contenido adiposo.

Impresión:
Ateromatosis aórtica.